Tomografía computada de tórax
Hallazgos: Árbol traqueo-bronquial principal permeable. No se observa imágenes de condensación ni nódulos sospechosos. Opacidades en vidrio esmerilado peribroncovasculares y periféricas en el segmento posterior del lóbulo superior derecho, del segmento lateral del lóbulo medio, en segmentos anteriores de lóbulos superiores y en el segmento superior del lóbulo inferior izquierdo. Atelectasias subsegmentarias basal posterior, superior del lóbulo inferior derecho, lingulares y en todos los segmentos basales del lóbulo inferior izquierdo. Superficies pleurales y pericardio sin alteraciones. Corazón de tamaño normal. Grandes vasos mediastínicos de trayecto y calibre normales. Linfonodo subaórtico izquierdo de 9 mm, no se observan otros linfonodos mediastínicos ni hiliares aumentadas de tamaño. Esqueleto torácico sin lesiones de aspecto agresivo. Espondilosis dorsal.
Impresión diagnóstica: Opacidades en vidrio esmerilado bilaterales, que sugieren proceso inflamatorio.